Tomografía computada de tórax
Antecedentes clínicos: Tabaquismo.
Hallazgos: Tráquea y bronquios permeables. Parénquima pulmonar de estructura conservada, sin focos de condensación o nódulos mayores de 3 mm. Escasas opacidades irregulares apicales bilaterales de aspecto residual. No se observa derrame o engrosamiento pleural. Aorta torácica de trayecto y calibre conservado. Arteria pulmonar de calibre normal. Corazón de tamaño normal. Leve cantidad de líquido pericárdico. No se observan adenopatías hiliares o mediastínicas. Linfonodos cervicales inferiores y axilares normales. Estructura ósea sin lesiones destructivas o infiltrativas.
Impresión diagnóstica: Examen sin hallazgos significativos.